TC de tórax
Hallazgos: Árbol traqueo-bronquial principal permeable. Leve dilatación bronquial cilíndrica en lóbulos inferiores. Pulmones sin imágenes de condensación. En segmento basal posterior del lóbulo inferior izquierdo se identifica nódulo pulmonar de 8 mm con broncograma aéreo y márgenes irregulares, pero que no presenta cambios respecto a AngioTC de 2015. Tenue patrón de atenuación en mosaico bilateral, con algunas áreas de atrapamiento aéreo. No se identifica derrame pleural. Pericardio sin alteraciones. Corazón de tamaño normal. Calcificaciones en arterias coronarias. Grandes vasos mediastínicos de trayecto normal, con marcada ateromatosis calcificada aórtica y en menor medida del tronco arterial braquiocefálico derecho y arteria subclavia izquierda. Tronco de arteria pulmonar mide 30 mm. No se observan linfonodos mediastínicos aumentados de tamaño. Esqueleto torácico sin lesiones. Nódulo hipodenso tiroideo izquierdo de 16 mm. Pequeña hernia hiatal por deslizamiento.
Impresión diagnóstica: Nódulo pulmonar del lóbulo inferior izquierdo, sin cambios desde 2015. Bronquiectasias en lóbulos inferiores y algunos signos de enfermedad de la vía aérea pequeña. Ateromatosis aórtica, coronaria y supraaórtica. Nódulo tiroideo izquierdo. Hernia hiatal.